TC de tórax

Descripción de hallazgos:
Árbol traqueo bronquial principal permeable. No se observan focos de condensación. Mínimo enfisema pulmonar paraseptal en los lóbulos superiores. Dos nódulos calcificados en el lóbulo superior derecho de 7 y 4 mm, benignos. No se observa derrame pleural ni neumotórax. Aumento de calibre de la arteria pulmonar y aorta ascendente, las que miden 30 y 40 mm, respectivamente. Placas ateromatosas calcificadas aórticas, en troncos supraaórticos y arterias coronarias, las que predominan en el arco aórtico. Corazón de tamaño normal. No se observa derrame pericárdico. Gruesas calcificaciones en el plano valvular aórtico y finas en plano valvular mitral. No se observa linfonodos mediastínicos aumentados de tamaño. Esqueleto torácico sin alteraciones en sus porciones visibles.

Impresión:
Dilatación de la aorta ascendente y signos de valvulopatía aórtica. Ateromatosis cálcica aórtica, de troncos supraaórticos y de arterias coronarias. Mínimo enfisema pulmonar. Aumento de calibre de la arteria pulmonar, lo que puede traducir hipertensión pulmonar.